TOMOGRAFÍA COMPUTADA DE TÓRAX
HALLAZGOS: Vía aérea central principal permeable. No identifico imágenes de condensación ni nódulos pulmonares de aspecto sospechoso. Corazón de tamaño normal. Pericardio fino, sin derrame. Superficies pleurales sin alteraciones. No se identifican adenopatías mediastínicas. Grandes vasos mediastínicos permeables, de calibre conservado. Menor diámetro de la vena yugular derecha. Esqueleto torácico sin lesiones agresivas evidentes.
IMPRESIÓN: Estudio torácico sin hallazgos patológicos significativos.